Tomografía computada de tórax

Hallazgos:
Árbol traqueo-bronquial principal permeable. Numerosas pequeñas opacidades nodulares en vidrio esmerilado que comprometen ambos lóbulos inferiores y el segmento posterior del LSD. Leve derrame pleural bilateral. Signos de edema del intersticio axial Aumento de tamaño global cardiaco. Stent coronario en arteria descendente anterior. No se identifica derrame pericárdico. Grandes vasos mediastínicos de trayecto y calibre normales. Ateromatosis aórtica parcialmente calcificada. No se observan linfonodos mediastínicos ni hiliares aumentados de tamaño. Marcapasos en región pectoral izquierda con extremo de electrodos en aurícula y ventrículo derechos. Esqueleto torácico sin lesiones infiltrativas ni traumáticas. Calcificación del ligamento longitudinal anterior de múltiples segmentos dorsales contiguos.

Impresión:
Hallazgos compatibles con Neumonía multifocal con patrón tipico para COVID-19. Leve derrame pleural bilateral y aumento de grosor del intersticio axial, probablemente edema cardiogénico. Cardiomegalia global. Ateromatosis aórtica. Hiperostosis esquelética idiopática difusa.